Descripción de hallazgos: Tráquea y bronquios principales permeables. Engrosamiento leve de las paredes bronquiales en los lóbulos inferiores, con impactaciones mucosas de la vía aérea distal a derecha y mínima dilatación bronquiolar. No se observa focos de condensación pulmonar. Atelectasia subsegmentaria anterior en el lóbulo superior derecho. Nódulo pulmonar sólido en el segmento lateral del lóbulo medio, mide 4 mm (imagen 129). Pleura y pericardio sin alteraciones. Grandes vasos mediastínicos de trayecto calibre normal. Finas calcificaciones parietales en el arco aórtico. Corazón de tamaño normal. No se observa linfonodos mediastínicos ni hiliares mayores de 10 mm. No se identifica lesiones óseas traumáticas ni de aspecto agresivo. Leve incurvación escoliótica en columna dorsal media de convexidad derecha.
Impresión: Pequeño nódulo pulmonar en lóbulo medio, de naturaleza indeterminada.